Tomografía computada de tórax
Descripción de hallazgos: Árbol traqueo bronquial principal permeable. Algunas bronquiectasias cilíndricas en lóbulos superiores y lóbulo medio. No se observan focos de consolidación ni nódulos pulmonares sospechosos. Algunos micronódulos en los lóbulos superiores. Engrosamiento pleural, condensación periférica en los lóbulos superiores, asociado a bronquiolectasias y bronquiectasias por tracción, distorsión de la arquitectura del parénquima adyacente. Retículo intralobulillar de predominio subpleural, asociado a bronquiectasias y bronquiolectasias por tracción, de leve predominio basal, más destacado en el lado derecho. Zona focal de panalización en la región basal del pulmón izquierdo y en el lóbulo medio. Derrame pleural laminar derecho. Corazón de tamaño normal. No se observa derrame pericárdico. Placas de ateroma calcificadas aórticas. El tronco de la arteria pulmonar es de calibre normal. Pequeños linfonodos hiliares aumentados de tamaño hasta 10 mm. Tejido con densidad partes blandas en el mediastino que se extiende desde la región subcarinal hacia caudal hasta el nivel de la vena pulmonar inferior derecha, siguiendo un trayecto paravertebral anterior derecho, parcialmente delimitado, mide aproximadamente 58 x 35 x 13 mm, que no ejerce efecto de masa sobre las estructuras adyacentes y presenta un discreto plano de clivaje adiposo con los cuerpos vertebrales. Esqueleto torácico sin lesiones infiltrativas ni traumáticas. Pectus excavatum.
Impresión: Enfermedad pulmonar difusa con patrón de neumonía intersticial usual. Cambios fibrosos apicales periféricos con patrón que sugiere una fibroelastosis pleuropulmonar asociada. Lesión nodular sólida subcarinal que puede corresponder a una adenopatía. Ateromatosis aórtica.